Hallazgos:
Aorta torácica de calibre y trayecto conservados en todos sus segmentos. Aneurisma de la aorta abdominal infrarrenal, alcanza un diámetro máximo de 60 mm, está parcialmente trombosado con un lumen efectivo de 42 mm. Presenta un cuello de 8 mm a la arteria renal izquierda, tiene una longitud aproximada de 90 mm, sin extensión a arterias ilíacas. Presenta imágenes sugerentes de rotura, que determina contenido hemático extenso en retroperitoneo con extensión a la cavidad peritoneal. No se demostró extravasación activa del medio de contraste. Extensas placas parietales parcialmente calcificadas en aorta toracoabdominal y arterias ilíacas, produciendo en la arteria ilíaca común izquierda estenosis aproximada de un 70% del lumen. Placas en el origen del tronco celíaco, arteria mesentérica superior y arterias renales, que no determinan estenosis mayor de un 50%. Arteria mesentérica inferior no visulizada. Arterias renales permeables, de calibre conservado. Eje porto-espleno-mesentérico y venas hepáticas permeables. Vena cava inferior colapsada. Venas iliacas comunes, iliacas internas e iliacas externas permeables, de calibre normal. Tronco de la arteria pulmonar de 25 mm de diámetro. Corazón de tamaño normal. Calcificaciones coronarias. Adenopatía hiliar derecha de hasta 19 mm, inespecífica. Superficies pleurales y pericardio sin alteraciones. Árbol traqueo-bronquial principal permeable. Tubo traqueal a 20 mm de la carina. Enfisema paraseptal y centrolobulillar de predominio en lóbulos superiores. Fenómenos hipoventilatorios bibasales. Hígado, vía biliar, vesícula biliar, páncreas, bazo, riñones, glándulas suprarrenales, vejiga y próstata sin alteraciones. Estómago poco distendido. Intestino delgado y colon de calibre normal. Diverticulos de colon sin signos de complicación. No se observa linfonodos retroperitoneales mayores a 10 mm.

Impresión:
Aneurisma de la aorta abdominal infrarrenal, con signos de rotura, sin extravasación activa actual. Extenso retrohemoperitoneo y hemoperitoneo. Ateromatosis aortoilíaca, de ramas viscerales y arterias coronarias, según lo descrito. Moderado enfisema pulmonar. Adeonpatía hiliar derecha, inespecífica. Diverticulosis colica, sin signos de complicación.